TC de tórax

Hallazgos:
Examen técnicamente adecuado, con buena opacificación de la arteria pulmonar y sus ramas. Defectos de llene intraluminales, periféricos, ubicados en rama para el lóbulo inferior derecho con extensión a ramas segmentarias basal posterior, lateral y anterior derechos. Otro defecto de llene subsegmentario basal posterior izquierdo, compatibles con trombos agudos. Tronco de la arteria pulmonar de 23 mm de diámetro. Cámaras cardiacas de tamaño conservado, con relación VD/VI menor a 1. Superficie pericárdica sin alteraciones. Grandes vasos mediastínicos de calibre conservados. No se observan linfonodos mediastínicos ni axilares aumentados de tamaño. No se observa derrame pleural. Árbol traqueo-bronquial principal permeable. Pulmones adecuadamente insuflados, sin foco de condensación ni nódulos sospechosos. En el esqueleto torácico no se observan lesiones óseas destructivas. Pequeños focos de enostosis bilaterales en cabezas humerales, de hasta 1300 UH.

Impresión diagnóstica:
Tromboembolismo pulmonar agudo bilateral, sin signos de sobrecarga ventricular.